Informe de TC de tórax
Hallazgos: Tubo traqueal bien posicionado. Tráquea y bronquios principales permeables. Foco de condensación en segmento superior y basal posterior del lóbulo inferior izquierdo. También se identifican otros pequeños focos de condensación nodulares y opacidades centrolobulillares en segmentos apicoposterior del lóbulo superior izquierdo, segmento anterior del lóbulo superior derecho y en ambos lóbulos inferiores. Se asocian a engrosamiento bronquial y algunas imágenes de impactación mucosa en los segmentos basales de ambos lóbulos inferiores. Mínima cantidad de líquido pericárdico. Derrame pleural laminar izquierdo. Silueta cardíaca de tamaño normal. Grandes vasos mediastínicos de trayecto y calibre normales. Pequeña placa calcificada en el arco aórtico. La arteria vertebral izquierda nace del arco aórtico como variante anatómica. No se observan linfonodos mediastínicos aumentados de tamaño. Catéter venoso central derecho con extremo distal en vena cava superior. Sonda enteral avanzada infradiafragmática. Resto sin cambios.
Impresión diagnóstica: Han aparecido un foco de condensación en lóbulo inferior izquierdo y otros pequeños múltiples focos nodulares y opacidades centrolobulillares, de aspecto infeccioso inflamatorio. Leve derrame pleural izquierdo y mínimo pericárdico.